TC de tórax

Descripción de hallazgos:
Árbol tráqueo-bronquial principal permeable. Grandes vasos mediastínicos de calibre normal. Tronco arterial braquicefalico derecho de trayecto tortuoso. No se observa linfonodos mediastínicos aumentados de tamaño. Pulmones hipoinsuflados, sin sombras de condensación ni nódulos. Opacidades subpleurales en ambas bases pulmonares, de aspecto hipoventilatorio. No se observa derrame pleural. Corazón de tamaño normal. Derrame pericárdico laminar. Lesiones líticas en algunos cuerpos vertebrales y arcos costales, estas últimas con componente de partes blandas asociado.